TC de tórax

Descripción de hallazgos:
Traquea y bronquios principales permeables. Banda atelectasica, de aspecto retràctil en segmeto anterior del lóbulo superior derecho. Resto de los campos pulmonares bien expandidos. No hay condensaciones. No hay signos de enfermedad de vía aérea pequeña. No se observa derrame pleural. Corazón de tamaño normal. No hay derrame pericardico. No se identifican Linfoadenopatías mediastínicas. Contenido denso en vesìcula.

Impresión diagnóstica:
Banda atelectásica en segmento anterior del lóbulo superior derecho. Colelitiasis.